Tomografía computada de tórax
Hallazgos: Árbol traqueo-bronquial principal permeable. Pulmones adecuadamente insuflados, sin imágenes de condensación. En los segmentos anterior y posterior del lóbulo superior derecho, se observa pequeños nódulos en vidrio esmerilados centrolobulillares, asociado a opacidades en vidrio esmerilado peribroncovasculares, no visualizados en examen de 2015. Nódulos sólidos en los segmentos basales anteromedial y lateral del lóbulo inferior izquierdo de 5 mm, de similar tamaño respecto a informe de enero. Nódulo poligonal de 4 mm adyacente a la cisura mayor derecha, compatible con linfonodo intrapulmonar, sin cambios. Pequeño nódulo calcificado menor de 2 mm en segmento anterior del lóbulo superior, benigno, sin cambios. Superficies pleurales y pericardio sin alteraciones. Corazón de tamaño normal. Grandes vasos mediastínicos de trayecto y calibre normales. Ateromatosis aórtica y coronaria. Cambios de cirugía de revascularización miocárdica. No se observa adenopatías mediastínicas. Tiroides aumentada de tamaño en forma difusa. Espondilosis dorsal. No se observa lesiones óseas destructivas. Alambres de esternotomía continuos.
Impresión: Nódulos y opacidades en vidrio esmerilado en lóbulo superior derecho, de aspecto inflamatorio. Nódulos sólidos del lóbulo inferior izquierdo, sin variaciones de tamaño respecto a exámenes previos. Ateromatosis aorto-coronaria. Bocio leve.